HALLAZGOS: Se obtiene adecuada opacificación de grandes vasos mediastínicos. Tronco de la arteria pulmonar de calibre normal (2,34 cm). En la región cervical se observa numerosas adenopatías para traqueales derechas de hasta 2,5 cm que comprimen parcialmente el lóbulo derecho de la tiroides. Masa confluente de adenopatías en mediastino medio en situación paratraqueal derecha, de 5,7 cm de diámetro en el eje mayor. Desplaza la arteria pulmonar derecha y comprime parcialmente el bronquio fuente y bronquio del lóbulo superior derecho. En el núcleo del lóbulo superior derecho se observa un nódulo de contorno lobulado 2,3 cm de diámetro que engloba parcialmente el bronquio del segmento posterior y apical de este lóbulo, sin amputarlos. En el segmento apical del lóbulo superior derecho se observa un nódulo espiculado de 1,3 cm. La pared posterior del bronquio del lobulo superior derecho y bronquio fuente se observa discretamente engrosadas. Enfisema centro lobulillar principalmente en ambos lóbulos superiores y mayor a derecha y lóbulo medio derecho. Se observan una bula de 1,8 cm en la língula. Se observan nódulos de aspecto inespecífico, uno ubicado en el segmento posterior del lóbulo superior derecho de 6,5 mm, un nódulo de 4 mm ubicado en el segmento lateral del lóbulo medio, un nódulo de 4 mm en el segmento anterior del lóbulo superior izquierdo, un nódulo de 2 mm en el segmento basal posterior del lóbulo inferior izquierdo. No se observa derrame pleural. Nodulo suprarrenal derecho.
IMPRESIÓN DIAGNÓSTICA: Masa confluente de adenopatías mediastínicas y adenopatías cervicales, asociadas a dos lesiones pulmonares de aspecto neoplásico en el lóbulo superior derecho. Nódulos pulmonares de aspecto indeterminado en los segmentos descritos. Enfisema pulmonar.